Informe de TC de tórax
Descripción de hallazgos: Arbol traqueobronquial permeable, de trayecto normal. En el lóbulo inferior izquierdo se observa atelectasia subsegmentaria. Bronquiectasias varicosas en el segmento anterior del lóbulo superior derecho. Nódulo pulmonar sólido de 6 mm en lóbulo inferior derecho. Grandes vasos mediastínicos de trayecto y calibre normales. La aorta ascendente mide 28 mm y la descendente 20 mm, y presentan calcificaciones parietales. El tronco de la arteria pulmonar mide 26 mm de diámetro. Calficaciones parietales aórticas y en arterias coronaria. Corazón aumentado de tamaño especialmente de la aurícula izquierda. Engrosamiento de la válvula mitral. Pericardio sin alteraciones. Adenopatía hiliar derecha de 15 mm. Linfonodos mediastínicos sin alteraciones. No se observa derrame pleural. Lesiones escleróticas en los cuerpos vertebrales de T9 y T12.
Impresión diagnóstica: Bronquiectasias en el lóbulo superior derecho. Pequeño nódulo pulmonar en el pulmón derecho de naturaleza indeterminada. Adenopatía hiliar derecha. Ateroesclerosis calcificada aórtica y de arterias coronarias. Cardiomegalia de predominio auricular izquierdo.